DESCRIPCIÓN DE HALLAZGOS: Tráquea y bronquios principales permeables. Vasos mediastínicos de trayecto y calibre conservados. Tronco de arteria pulmonar mide 27 mm. No se observan defectos de llene evidentes, en este estudio no dirigido. No se observa focos de condensación. Nódulo pulmonar sólido de morfología poligonal en el segmento basal anterior del LID, de 5mm (imagen 198), sin cambios. Nódulos sólidos de 3 mm en el segmento basal lateral de LID (imagen 149) más segmento basal lateral del lóbulo inferior izquierdo (imagen 210) y en el LM (imagen 156), sin cambios. Nódulo calcificado en la língula de 3 mm, benigno (imagen 182), sin cambios. No se constata presencia de nuevas imágenes nodulares. No se observa derrame pleural . Corazón de tamaño normal. No se observa derrame pericárdico. No se observan linfonodos cervicales, mediastínicos, axilares ni hiliares mayores de 10 mm. Las adenopatías paracardíacas derechas continúan disminuyendo de tamaño, actualmente se delimita de tres linfonodos, el mayor de 9 mm. Esqueleto torácico sin lesiones destructivas ni infiltrativas evidentes.
IMPRESIÓN DIAGNÓSTICA: Adenopatías paracardíacas derechas, de menor tamaño. Pequeños nódulos pulmonares bilaterales, estables.